Tomografía computada de tórax

Hallazgos:
Árbol traqueo - bronquial permeable con engrosamiento bronquial. No observo imágenes de condensación. Se observa nódulo solido de 6 mm en segmento basal lateral de lóbulo inferior izquierdo. Además, se observan opacidades nodulares confluentes en el lóbulo inferior izquierdo, de hasta 15 mm (imagen 228) Áreas de enfisema centrolobulillar confluentes en ambos lobulos superiores, leve en lobulo medio y ambos lóbulos inferiores. Leve enfisema paraseptal en ambos lóbulos superiores. Opacidades en vidrio esmerilado en laa regiones inferiores y posteriores de predominio periférico asociado a tenue reticulado. No se observan bronquiectasias por tracción o panal. Superficies pleurales y pericardio sin alteraciones. Corazón de tamaño normal. Grandes vasos mediastínicos de trayecto y calibre normales. Tronco de la arteria pulmonar mide 23 mm. No se observan linfonodos mediastínicos mayores a 10 mm. Esqueleto torácico sin lesiones traumáticas ni destructivas. Quistes hepáticos. Colelitiasis como hallazgo incidental.

Impresión diagnóstica:
Enfisema pulmonar moderado. Signos de enfermedad pulmonar intersticial relacionada al tabaco (RB-ILD o DIP). Nódulos pulmonares basales izquierdos de naturaleza indeterminada. Se sugiere control en 6 meses.